INFORME DE TC DE TÓRAX
DESCRIPCIÓN DE HALLAZGOS: Árbol tráqueo-bronquial principal permeable. Ascenso del hemidiafragma derecho, sin cambios. No se observa focos de condensación. Atelectasia parcial de la língula, sin cambios. Persiste nódulo pulmonar sólido en el segmento anterior del LID (imagen 140) de 9 mm con calcificaciones en su interior, asociado a bandas parenquimatosas de aspecto residual, sin cambios significativos. Pequeño nódulo de 3 mm en el segmento apical del lóbulo superior derecho (imagen 38), sin cambios significativos respecto a estudio previo. Superficies pleurales y pericardio sin alteraciones. Grandes vasos mediastínicos de trayecto y calibre conservado. Placas de ateroma en la aorta, vasos supraaórticos y arterias coronarias. Corazón de tamaño normal. Linfonodos calcificados hiliares y mediastínicos, sin cambios. No se observa adenopatías mediastínicas. No se observa lesiones óseas traumáticas ni destructivas del esqueleto torácico. Pequeña hernia hiatal por deslizamiento, sin cambios. Monorreno izquierdo.
IMPRESIÓN DIAGNÓSTICA: Control de nódulo pulmonar derecho, sin cambios significativos respecto a estudios previos. Ateromatosis aortocoronaria.